HALLAZGOS: Árbol traqueo-bronquial principal permeable. No se observa imágenes de condensación ni nódulos sospechosos. Nódulo de 2 mm calcificado en LSD (imagen 146), benigno. Nódulo poligonal subpleural en LII (imagen 254), con características de linfonodo intrapulmonar. Superficies pleurales y pericardio sin alteraciones. Corazón de tamaño normal. Grandes vasos mediastínicos de trayecto y calibre normales. No se observan linfonodos mediastínicos aumentados de tamaño. Tiroides aumentada de tamaño, con contornos globulosos y nódulos bilaterales de hasta 15 mm. Esqueleto torácico sin lesiones de aspecto agresivo. Cambios degenerativos multisegmentarios de la columna dorsal.
IMPRESIÓN: Bocio multinodular. Se sugiere complementar con ecotomografía tiroidea. Resto sin hallazgos de significado patológico.